TC DE TÓRAX
HALLAZGOS: Tráquea y bronquios fuentes permeables. Ascenso del hemidiafragma izquierdo. Ha disminuido significativamente la condensación y atelectasia de los lóbulos inferiores, persistiendo algunas áreas de relleno alveolar periféricas. Enfisema paraseptal y centrolobulillar bilateral, mayor en los lóbulos superiores. Tenues opacidades en vidrio esmerilado pulmonares bilaterales de predominio central, posiblemente por edema intersticial en regresión. Derrame pleural laminar izquierdo. No se observa neumotórax. Placas de ateroma parietales parcialmente calcificadas aórticas y en troncos supraaórticos. Imagen hipodensa periférica en vena yugular interna izquierda derecha, que puede corresponder a trombo. Algunos linfonodos paratraqueales superiores e inferiores derechos menores de 10 mm. Disminución del aumento de densidad del tejido adiposo pericarotideo derecho. Catéter venoso subclavio izquierdo, con extremo insinuado en aurícula derecha. Sondas enterales con extremos infradiafragmáticos.
IMPRESIÓN DIAGNÓSTICA: Condensación y atelectasia parcial de los lóbulos inferiores, con significativa disminución respecto a estudio previo. Derrame pleural laminar izquierdo. Ateromatosis cálcica aórtica y de troncos supraaórticos. Enfisema pulmonar.